Tomografía computada de tórax

Descripción de hallazgos:
En el segmento superior del lóbulo inferior izquierdo se identifica una opacidad focal de 3,6 cm de diámetro en el eje mayor, de contornos discretamente irregulares y con algunas imágenes aisladas de broncograma en su espesor. Contacta con la superficie pleural en una extensión de aproximadamente 3 cm. Tres pequeños nodulos menores de 5 mm de diámetro en el segmento posterior del lóbulo superior derecho. En ambos lóbulos inferiores se observan algunas densidades irregulares y reticulares intra lobulillares asociadas a bronquiolectasias por tracción lo que indica compromiso intersticial posiblemente con algún grado de fibrosis. Calcificaciones parietales aórticas. Calcificaciones en arterias coronarias. No se observa linfonodos mediastínicos mayores de 1 cm de diámetro en el eje menor. No se observa nódulos en las glándulas supra renales. Cámara cardiaca de tamaño dentro de rangos normales.

Impresión diagnóstica:
Lesión focal del segmento superior del lóbulo inferior izquierdo de aspecto neoplásico. Pequeños nódulos pulmonares de naturaleza indeterminada. Escasos fenómenos de fibrosis cortical en los lobulos inferiores, acordes a la edad de la paciente. Ateromatosis calcica aortica y coronaria.